Hallazgos:
Árbol traqueo-bronquial permeable. El nódulo del lóbulo inferior derecho se ha excavado completamente y se observa actualmente como una lesión "quística". El nódulo del lóbulo superior izquierdo. También se ha excavado completamente se observa una lesión "quística" de pared fina. No se observan focos de condensación. Opacidades en vidrio esmerilado parcheadas en lóbulo inferior izquierdo, similares con respecto al estudio previo. Corazón de tamaño normal. Grandes vasos mediastínicos de trayecto y calibre normal. Tronco de la arteria pulmonar mide 24 mm. No observo linfonodos mediastínicos. Esqueleto torácico sin lesiones óseas destructivas. Espondilosis dorsal. Reservorio de quimioterapia pectoral derecho, con extremo distal de catéter en vena cava superior. Quiste renal derecho.

Impresión:
Disminución de tamaño de nódulos pulmonares y extensa excavación. Opacidades en vidrio esmerilado del lóbulo inferior izquierdo sin variaciones.